HALLAZGOS: La aorta torácica ascendente se observa dilatada hasta 73 mm asociado a la presencia de flap de diseccion que se origina a nivel de los senos de Valsalva y se extiende inmediatamente proximal al troncobraquiocefálico sin comprometerlo. El falso lumen presenta opacificación con medio de contraste Se logra adecuado contraste a nivel de arteria pulmonar y sus ramas segmentarias. Arteria pulmonar de calibre levemente aumentado, mide hasta 32 mm de diámetro maximo. Leve aumento de tamaño de cavidades cardiacas. Ateromatosis del cayado de la aorta torácica y coronario. Árbol tráqueo-bronquial principal de calibre normal y permeable. Pulmones bien insuflados, sin condensación ni nódulos. No hay derrame pleural ni neumotórax. No se observa linfonodos mediastínicos mayores a 10 mm.
IMPRESIÓN: Dilatación aneurismática de la aorta torácica asociado a disección tipo Stanford A Ateromatosis del cayado de la aorta y coronaria. Leve aumento de tamaño de cavidades cardiacas.